Hallazgos: Árbol traqueobronquial principal permeable. No se observan focos de condensación ni nódulos pulmonares mayores a 5 mm. Bandas atelectásicas subsegmentarias en segmentos basales del LII, língula y lóbulo medio. Trazas de enfisema centrilobulillar bilateral. Sin derrame pleural ni engrosamientos pleurales. Grandes vasos mediastínicos de trayecto y calibre normales. Ateromatosis cálcica aórtica y de vasos supraaórticos. Corazón de tamaño normal, sin derrame pericárdico. No se observa linfonodos mediastínicos aumentados de tamaño. Nódulo tiroideo hiperdenso izquierdo de 5 mm. Esqueleto óseo torácico sin lesiones de aspecto agresivo, en particular no se identifican rasgos de fracturas costales. Densidad asimétrica en la mama izquierda de 7 mm hacia los cuadrantes inferiores. Clips quirúrgicos en el lecho vesicular.
Impresión: No se observan evidentes lesiones óseas. Ateromatosis aórtica y de vasos supraaórticos. Pequeña densidad asimétrica en la mama izquierda.